Descripción de hallazgos: Árbol traqueo-bronquial principal permeable. No se observa imágenes de condensación ni signos de enfermedad intersticial. Nódulo pulmonar de 5 mm en el segmento superior del lóbulo inferior derecho (imagen 147). Otros nódulos sólidos de menor tamaño (imagen 82 y 117). Superficie pleural y pericardio sin alteraciones. Corazón de tamaño conservado. Pequeña calcificación parietal aórtica. Grandes vasos mediastínicos de trayecto y calibre conservados. El tronco la arteria pulmonar mide 24 mm. Pequeña hernia hiatal por deslizamiento. Linfonodos mediastínicos menores de 10 mm. No se observan lesiones óseas traumáticas ni destructivas. Cálculo en el lumen vesicular.
Impresión diagnóstica: Nódulos pulmonares pequeños, inespecíficos. Hernia hiatal. Colelitiasis.